Informe de TC de tórax

Descripción de hallazgos:
Examen técnicamente adecuado, con buena opacificación de la arteria pulmonar y sus ramas. No se observan defectos de llene en el árbol arterial pulmonar compatibles con trombos. Tronco de la arteria pulmonar de tamaño normal, mide 24 mm de diámetro. Cavidades cardiacas de tamaño conservado, con relación VD/VI < 1. Grandes vasos mediastínicos sin alteraciones. No se observan linfonodos mediastínicos aumentados de tamaño. Pulmones adecuadamente insuflados, opacidad lineal de aspecto secuelar en el lóbulo medio derecho. . Superficies pleurales y pericardio sin alteraciones. Árbol traqueo-bronquial principal permeable. Esqueleto torácico sin lesiones.

Impresión:
Examen sin evidencias de tromboembolismo pulmonar.